Tomografía computada de tórax
Hallazgos: En la língula se observa disminución de volumen y bronquiectasias varicosas, lo que se asocia a ocupación del espacio aéreo de distribución peribronquial, que es responsable de la opacidad nodular visible en la radiografía. Pequeño Granuloma calcificado en el lóbulo superior derecho. En el lóbulo superior derecho se observan dos pequeñas opacidades nodulares de 2 y 3 mm. Nódulo de 4 mm. en el segmento posterior del lóbulo inferior derecho. Superficies pleurales normales. Grandes vasos de configuración y calibre normal. Ateromatosis aórtica y de arterias coronarias. Linfonodos mediastínicos calcificados. Corazón de tamaño normal. No se observa linfonodos mediastínicos aumentados de tamaño. Bocio dependiente principalmente de lóbulo derecho con extensión hacia el tórax.
Impresión diagnóstica: Bronquiectasias en la língula asociado a ocupación del espacio aéreo peribronquial que corresponde a la imagen nodular visible en radiografía. Pequeño nódulo pulmonar derecho y opacidades nodulares en el lóbulo superior derecho de aspecto tomográfico indeterminado. Ateromatosis aórtica y de arterias coronarias. Bocio endotorácico.